INFORME DE TC DE TÓRAX
HALLAZGOS: Árbol traqueo-bronquial principal permeable, con opacidades rodeando pared lateral de la tráquea que se movilizan con reflejo de tos, compatibles con secreciones bronquiales. Engrosamiento difuso de paredes bronquiales de predominio en las bases. Algunas imágenes de impactación mucosa. Sin imágenes de condensación ni nódulos sospechosos. Bandas atelectásicas bibasales con leve vidrio esmerilado basal secundario a hipoventilación. Superficies pleurales y pericardio sin alteraciones. Corazón de tamaño normal. Leve dilatación de la raíz aórtica con un diámetro máximo de 41 mm. Resto de los grandes vasos mediastínicos de trayecto y calibre normales. Ateromatosis en segmento ascendente de la aorta. Pequeños linfonodos mediastínicos no mayores de 10 mm. Hernia hiatal por deslizamiento. Esqueleto torácico con cambios degenerativos. Sin lesiones traumáticas ni infiltrativas evidentes. Pequeña hernia diafragmática posterior izquierda. Se observa vesícula escleroatrófica con cálculo en su interior
IMPRESIÓN: Moderados signos inflamatorios bronquiales. Bandas atelectásicas bibasales. Leve dilatación de la raíz aórtica. Pequeña hernia hiatal. Vesícula escleroatrófica con cálculo en su interior.